Hallazgos: Aorta torácica de calibre y trayecto conservados en todos sus segmentos, con placas de ateroma calcificadas en el arco y aorta descendente. No se observa imágenes parietales espontáneamente densas ni flap de disección. Medidas de la raíz de aorta en tres cámaras: Segmento Medida (mm) Plano valvular 24 Porción sinusal 34 Unión sinotubular 31 Aorta ascendente proximal 34 Válvula aórtica tricúspide, con extensa calcificación del anillo valvular y de los velos valvulares. Tronco de la arteria pulmonar mide 27 mm de diámetro. Corazón de tamaño normal. Aumento de grosor de las paredes del ventrículo izquierdo. No se observa derrame pericárdico. Linfonodos mediastínicos de tamaño normal. Superficies pleurales sin alteraciones. Árbol traqueo-bronquial principal permeable. Pulmones sin imágenes de condensación. Pequeño foco de fibrosis en el segmento basal posterior del lóbulo inferior derecho, adyacente a osteofitos prominentes. Dos pequeños nódulos pulmonares de 2 y 3 mm en lóbulo superior derecho. Fina banda parenquimatosa apical derecha, de aspecto residual. Hernia hiatal por deslizamiento. Esqueleto torácico sin lesiones destructivas. Aumento de tamaño difuso de la glándula tiroides. Quistes de aspecto simple de 55 mm en lóbulo hepático derecho y en riñón derecho.
Impresión diagnóstica: Signos de valvulopatía aórtica, con extensas calcificaciones en anillo y velos valvulares. Hipertrofia ventricular izquierda. Ateromatosis cálcica aórtica. Hernia hiatal por deslizamiento.